TOMOGRAFÍA COMPUTADA DE TÓRAX

HALLAZGOS:
Árbol traqueo bronquial principal permeable. Pulmones adecuadamente insuflados. No se identifican imágenes de condensación. Nódulo sólido en el segmento posterior del lóbulo superior derecho de 5 mm (imagen 45). No corresponde a la imagen visible en la radiografía simple. No se observan otros nódulos sospechosos mayores de 3 mm. Superficies pleurales sin alteraciones. Corazón de tamaño normal. Pericardio sin alteraciones. Grandes vasos mediastínicos de trayecto y calibre conservados. No se identifica linfonodos mediastínicos aumentados de tamaño. Esqueleto torácico sin alteraciones.

IMPRESIÓN DIAGNÓSTICA:
Nódulo pulmonar derecho de naturaleza indeterminada.